Informe de TC de tórax

Descripción de hallazgos:
Arbol traqueobronquial principal permeable. El engrosamiento parietal de la tráquea inferior se ha resuelto casi completamente. Ya no se identifican las opacidades parenquimatosas del LID. No se observan imágenes de condensación ni nódulos pulmonares sospechosos. Superficies pleurales y pericardio sin alteraciones. Corazón de tamaño normal. Grandes vasos mediastínicos de trayecto y calibre normales. No se observan linfonodos mediastínicos aumentados de tamaño. Esqueleto torácico sin lesiones traumáticas ni infiltrativas evidentes.

Impresión:
Regresión de las pequeñas condensaciones nodulares basales derechas y el engrosamiento bronquial.